Hallazgos:
Árbol traqueo-bronquial principal permeable. Nódulo pulmonar de 6,3 mm en el lóbulo inferior izquierdo (imagen 250). Nódulo adosado un vaso en el lóbulo medio, de 3 mm (imagen 217). Los nódulos descritos no han variado y no han aparecido nuevos nódulos. No se observan focos de condensación. Superficies pleurales y el pericardio sin alteraciones. Corazón de tamaño normal. Grandes vasos mediastínicos de trayecto y calibre normales. No se observa linfonodos mediastínicos aumentados de tamaño. Esqueleto torácico sin lesiones traumáticas ni destructivas.

Impresión:
Nódulos pulmonares estables por mas de dos años, lo que otorga caracteres de benignidad.